TOMOGRAFÍA COMPUTADA DE TÓRAX
HALLAZGOS: Árbol traqueo-bronquial principal permeable. Pulmones adecuadamente insuflados, sin imágenes de condensación. Áreas de enfisema paraseptal y centrolobulillar bilateral de predominio apical. Múltiples formaciones quísticas subpleurales bilaterales en segmentos superiores de ambos lóbulos inferiores, que se agrupan formando áreas de panalización incipiente, asociado a ténues opacidades en vidrio esmerilado. Atenuación em mosaico de predomínio basal derecha. Nódulo sólido de 7 mm en segmento basal lateral derecho. Nódulo sólido de 4mm en segmento basal posterior derecho con centro hipodenso. Nódulo sólido de 5mm en segmento basal lateral izquierdo Nódulo paracisural izquierdo de 4mm. Nódulo apicoposterior izquierdo de 4mm. Nódulo apical derecho de 3 mm con centro de menor densidad. Superficies pleurales y pericardio sin alteraciones. Corazón de tamaño normal. Grandes vasos mediastínicos de trayecto y calibre normales. El tronco de la arteria pulmonar mide 26 mm. Dilatación aórtica leve a la altura del huso aórtico en relación a una placa de ateroma hipodensa. Mide 34 mm a este nivel. Calcificaciones parietales marginales aorto-coronarias. No se observan linfonodos mediastínicos aumentados de tamaño. Esqueleto torácico sin lesiones. Incidentalmente se observa una lesión focal hepática hipodensa de 35 mm
IMPRESIÓN DIAGNÓSTICA: Enfisema pulmonar y hallazgos sugerentes de enfermedad intersticial asociada al tabaco. Nódulos sólidos bilaterales de naturaleza indeterminada Ateromatosis aorto-coronaria Leve dilatación de aorta descendente proximal.